TC DE TÓRAX
HALLAZGOS: Válvula aórtica tricúspide con leve engrosamiento del velo posterior. Aorta torácica de calibre y trayecto conservados en todos sus segmentos. Presenta moderada ateromatosis desde el cayado aórtico hacia distal, con algunas placas irregulares principalmente en el arco áortico y algunas placas calcificadas. Normal nacimiento de arterias supra-aórticas, con arterias subclavias y carótidas permeables en los segmentos evaluables. Medidas de la aorta: Segmento Medida (mm) Anillo valvular aórtico 26.6 x 21 Porción sinusal 29 x 31 Unión sino-tubular 26 x 27 Aorta ascendente proximal 29 x 28 Arco aórtico transverso 30 x 31 Arco aórtico distal 27 x 27 Istmo 26 x 27 Aorta descendente 24.7 x 24.7 Tronco de la arteria pulmonar de 26 mm de diámetro. Corazón de tamaño normal. Placas de ateroma calcificado en arterias coronarias de predominio en arteria descendente anterior y circunfleja. Linfonodos mediastínicos de tamaño normal. Superficies pleurales y pericardio sin alteraciones. Árbol traqueo-bronquial principal permeable. Reticulo subpleural de leve predominio en segmentos posterobasales y bronquiolectasias por tracción. Tenues opacidades centrolobulillares en vidrio esmerilado y de predominio en segmentos posteriores. No se observan nódulos sospechosos mayores de 6 mm. Esqueleto torácico sin lesiones infiltrativas como traumáticas evidentes
IMPRESIÓN DIAGNÓSTICA: Estudio de aorta torácica con leve-moderada ateromatosis y algunos signos de inestabilidad. Ateromatosis de arterias coronarias. Signos enfermedad pulmonar intersticial inicial con escasos elementos de fibrosis.